Informe de TC de tórax
Hallazgos: Árbol tráqueo-bronquial principal permeable. Grandes vasos mediastínicos de trayecto y calibre normal. Pulmones bien insuflados, sin imágenes de condensación. Nódulo sólido de 6.6 mm en el segmento anterior del lóbulo superior derecho. Nódulo sólido de 5 mm en el segmento anterior del lóbulo inferior derecho. No se observa derrame pleural. No se observa linfonodos mediastínicos aumentados de tamaño. Corazón de tamaño normal. Leve cantidad de líquido perigástrico.
Impresión: Nódulos pulmonares de naturaleza indeterminada. Se sugiere controlar en 6 meses. Leve cantidad de líquido libre perigástrico.